TC de tórax
Antecedentes: Disfagia estudio.
Hallazgos: Artefactos de movimiento que limita parcialmente la evaluación. Tenue enfisema pulmonar centrolobulillar. Opacidades vidrio esmerilado de tipo hipoventilatorio basal bilateral. No se observan focos de condensación ni nódulos sospechosos. Superficies pleurales normales, sin derrame. Aorta torácica de calibre conservado con placas de ateroma, mayores en el cayado y aorta descendente. Arteria pulmonar de calibre conservado. Corazón aumentado de tamaño. Electrodos marcapasos en aurícula y VD. No se observan adenopatías hiliares o mediastínicas. Hernia hiatal por deslizamiento. No se observan engrosamientos parietales del esófago o dilatación. Bandas calcificados subcarinal e hiliar izquierdo. No se observan lesiones óseas.
Impresión diagnóstica: Sin hallazgos sugerentes de una lesión orgánica en el esófago. Pequeña hernia hiatal. Enfisema pulmonar. Cardiomegalia. Aterosclerosis aórtica.